Informe de TC de tórax

Hallazgos:
Vía aérea principal permeable. No se observan imágenes de condensación. Bandas atelectásicas en el segmento medial del LM y basales bilaterales. Nódulo sólido subpleural de 5 mm en el segmento superior del LID, con aspecto de linfonodo. Pequeño nódulo calcificado de 2 mm en el segmento superior del LII, de aspecto benigno. Superficies pleurales y pericardio sin alteraciones. Corazón de tamaño normal, con ateromatosis de vasos coronarios. Grandes vasos mediastínicos de trayecto y calibre normales, con ateromatosis aórtica y de vasos supraaórticos. No se observan adenopatías. Esqueleto torácico sin lesiones infiltrativas ni traumáticas evidentes.

Impresión:
Ateromatosis aortocoronaria y de vasos supraaórticos.